Descripción de hallazgos: Árbol traqueobronquial principal permeable. No se identifican focos de condensación ni nódulos pulmonares de aspecto sospechoso. Opacidades en vidrio esmerilado en el aspecto posterior de los lobulos inferiores. Superficies pleurales y pericardio sin alteraciones. Corazón de tamaño normal. Grandes vasos mediastínicos de trayecto de calibre normal. Ateromatosis aórtica. No se identifican linfonodos mediastínicos mayores de 10 mm. No se observan lesiones óseas de aspecto agresivo.
Impresión: Opacidades en vidrio esmerilado subpleurales de los lobulos infeirores, inespecificias, posiblemente por hipoventilación. Ateromatosis aórtica.